Informe de TC de tórax

Antecedentes:
TVP. Obs tromboembolismo pulmonar.

Hallazgos:
Tráquea y bronquios permeables. No se observan focos de condensación ni nódulos sospechosos. Superficies pleurales normales, sin derrame. En el territorio vascular pulmonar no se observan defectos de llene que sugieran trombos. El tronco de la arteria pulmonar es de calibre normal. Corazón de tamaño normal. La relación VD - VI es menor de 1. Aorta torácica de trayecto y calibre conservado. No se observan adenopatías hiliares o mediastínicas. Estructura ósea visible sin lesiones. Pequeñas hernias diafragmáticas posteriores con contenido adiposo.

Impresión:
Examen sin hallazgos sugerentes de tromboembolismo pulmonar.